Hallazgos: Tráquea y bronquios principales permeables. Pulmones adecuadamente insuflados, sin imágenes de condensación. Nódulo calcificado de 3 mm en el lóbulo superior derecho, benigno. Nódulo poligonal de 4 mm yuxtacisural en el segmento superior del lóbulo inferior izquierdo, con aspecto de linfonodo intrapulmonar. Grandes vasos mediastínicos de calibre y trayecto conservados. El tronco de la arteria pulmonar mide 26 mm, la aorta ascendente mide 29 mm y la aorta descendente mide 21 mm de diámetro mayor, respectivamente. No se observan linfonodos mediastínicos ni hiliares aumentados de tamaño. Corazón de tamaño normal. Pericardio sin alteraciones. No se observa derrame pleural ni neumotórax.
Impresión: Examen sin hallazgos patológicos.